Informe de TC de tórax

Hallazgos:
Vía aérea central permeable. Vía esmerilado de predominio periférico en todo los lóbulos pulmonares asociado a focos de condensación en segmentos basales posteriores de ambos lóbulos inferiores y algunas bandas parenquimatosas retractiles con disminución de volumen de ambos lóbulos inferiores. El compromiso pulmonar estimado de forma visual impresiona menor al 20%. No observo nódulos sospechosos. No se identifica derrame pleural ni neumotórax. Corazón de tamaño normal, sin derrame pericárdico. Grandes vasos mediastínicos de trayecto y calibre normales. No identifico adenopatías mediastínicas ni axilares. Esqueleto óseo torácico sin lesiones óseas de aspecto agresivo.

Impresión:
Neumonía multifocal con patrón altamente sugerente de COVID-19.